Informe de TC de tórax

Antecedente clínico: Estudio bronquiectasias. Inmunodeficiencia común variable. [NÚMERO],0 Hallazgos. Tráquea y bronquios principales permeables. Bronquiectasias bilaterales sin cambios significativos. Han disminuido las imágenes de impactación mucosa bronquial. Persisten algunos nódulos centrolobulillares en el lóbulo superior derecho. Opacidades irregulares de aspecto residual en el vértice ambos lóbulos superiores, sin cambios. No se observa focos de condensación ni nódulos pulmonares de carácter sospechoso. Superficies pleurales y pericárdica sin alteraciones. Corazón de tamaño normal. Grandes vasos mediastínicos de calibre y trayecto normales. No se observan linfonodos mediastínicos aumentados de tamaño. Esqueleto torácico sin lesiones traumáticas ni infiltrativas evidentes.

Impresión diagnóstica:
Bronquiectasias bilaterales e imágenes de impactación mucosa bronquial. Diminución de los signos de bronquiolitis en relación a examen previo.